TC de tórax
Antecedentes: Control de salud.
Descripción de hallazgos: Tráquea y bronquios de bifurcación de calibre normal, permeables. No se identifica lesiones nodulares pulmonares sospechosas ni áreas de condensación. Leve enfisema paraseptal y centrolobulillar . Algunos nódulos centrolobulillares en vidrio esmerilado en lóbulos superiores de predominio periférico. Superficies pleurales lisas. Corazón de tamaño normal. Arteria pulmonar de calibre normal. Aorta calibre y trayecto normales, con placas de ateroma calcificadas en las paredes. No se observa adenopatías. No se identifica lesiones óseas.
Impresión: Leve enfisema pulmonar y signos de bronquiolitis respiratoria, posiblemente en relación con hábito tabáquico. Ateromatosis aórtica.